INFORME DE TC DE TÓRAX

HALLAZGOS:
Tráquea y bronquios principales permeables. Focos de condensación y opacidades en vidrio esmerilado en segmentos basales bilaterales, de predominio a izquierda, destacado un pequeño foco de condensación en el segmento basal medial izquierdo que presenta una pequeña área que podría corresponder a una cavitación. Además se observan algunas opacidades nodulares en vidrio esmerilado peribronquiales en el segmento posterior del LSD. Se asocian pequeñas imágenes de impactación mucosa en segmentos basales de ambos lóbulos inferiores. No se observan nódulos sospechosos. Corazón de tamaño normal. Superficies pleurales y pericardio sin alteraciones significativas. Grandes vasos mediastínicos de calibre y trayecto conservados. Ateromatosis calcificada en arco aórtico y porción descendente, arteria subclavia izquierda y tronco braquiocefálico.derecho. No se observan linfonodos mediastínicos aumentados de tamaño. Esqueleto torácico sin lesiones traumáticas o infiltrativas. Lesión hipodensa de 13 mm en el segmento hepático IV, no caracterizable en este estudio no contrastado, pero posiblemente quística.

IMPRESIÓN:
Los pequeños focos de condensación y opacidades en vidrio esmerilado en segmentos basales bilaterales, así como las opacidades nodulares peribronquiales en segmento posterior del LSD, impresionan de probable origen infeccioso-inflamatorio. Ateromatosis aórtica de vasos supraaórticos.